TOMOGRAFÍA COMPUTADA DE TÓRAX

HALLAZGOS:
Vía aérea principal permeable. No se identifica nódulos sospechosos ni condensaciones. Superficies pleurales sin alteraciones. Corazón de tamaño normal. Pericardio sin alteraciones. Calcificaciones en arterias coronarias. Grandes vasos mediastínicos de calibre y trayecto conservados. No se identifica linfonodos mediastínicos mayores de 10 mm. Esqueleto torácico sin lesiones agresivas. Ginecomastia bilateral.

IMPRESIÓN DIAGNÓSTICA:
Examen sin evidencia de enfermedad neoplásica intratorácica. Ateromatosis coronaria.